Tomografía computada de tórax
Descripción de hallazgos: Árbol traqueo-bronquial principal permeable. Pulmones adecuadamente insuflados, sin imágenes de condensación ni nódulos. Áreas de retículo subpleural en áreas declive, que impresionan en contexto hipoventilatorio. Superficies pleurales y pericardio sin alteraciones. Corazón de tamaño normal. Grandes vasos mediastínicos de trayecto y calibre normales. Varices periesofágicas. No se observan linfonodos mediastínicos aumentados de tamaño. Esqueleto torácico sin lesiones de aspecto agresivo. Acuñamiento anterior del cuerpo vertebral de T11, con discreto desplazamiento del muro posterior. Fracturas costales bilaterales antiguas. Pequeño nódulo tiroideo hipodenso izquierdo de 6 mm.
Impresión diagnóstica: Fractura vertebral de T11. Pequeño nódulo tiroideo. Varices periesofágicas. Fracturas costales bilaterales antiguas.